Tomografía computada de tórax

Antecedentes:
CA de colon en tratamiento con quimioterapia. Se compara con tomografía de noviembre del 2016.

Descripción de hallazgos:
Tráquea y bronquios permeables. No se observan focos de condensación. Un nódulo ubicado en el lóbulo superior izquierdo presenta un aumento significativo de su tamaño, medía 4 mm en el estudio previo y actualmente mide 9 mm (imagen 103). Los otros nódulos pulmonares se observan sin cambios significativos, con diferencias no mayores de 1 mm. No observa aparición de otros nódulos. Superficies pleurales normales, sin derrame. Aorta torácica y arteria pulmonar de calibre conservado. Corazón de tamaño normal. No se observan adenopatías hiliares o mediastínicas. Linfonodos cervicales inferiores y axilares normales. Estructura ósea sin lesiones destructivas o infiltrativas.

Impresión:
Aumento de tamaño de nódulo pulmonar en el lóbulo superior izquierdo. Resto de los nódulos pulmonares sin cambios significativos.